Hallazgos: Árbol traqueo-bronquial principal permeable. Se observan múltiples nódulos pulmonares sólidos, al menos 12, el mayor de ellos ubicado en el segmento medial del LM (imagen 68) mide 9 mm. Opacidades irregulares en los ápices, bilaterales, con retracciones pleurales, de aspecto cicatriciales. Engrosamiento focal pleural en los segmentos superiores derechos, con mayor probabilidad cicatricial. Tenue engrosamiento intersticial subpleural, bilateral con un gradiente apicobasal. Atelectasia subsegmentaria adyacente a la cisura menor. Corazón de tamaño normal, pericardio fino. Grandes vasos mediastínicos de trayecto y calibre normales. Ateromatosis cálcica en el arco aórtico. No se observan linfonodos mediastínicos ni hiliares mayores a 10 mm Esqueleto torácico sin lesiones.
Impresión: Los hallazgos descritos previamente podrían estar en contexto de enfermedad intersticial inicial Múltiples nódulos pulmonares bilaterales, de aspecto inespecífico.